TOMOGRAFÍA COMPUTADA DE TÓRAX
HALLAZGOS: Tráquea y bronquios principales permeables. Algunos tapones mucosos de la vía aérea pequeña principalmente en lóbulos superiores. Pulmones adecuadamente insuflados, sin imágenes de condensación ni nódulos sospechosos. Pequeñas atelectasias subsegmentarias bibasales. Derrame pleural laminar izquierdo. No observo derrame pericárdico. Corazón de tamaño normal. Grandes vasos mediastínicos de trayecto y calibre normales. Linfonodos cervicales, axilares y mamarios internos menores de 10 mm. Esqueleto torácico sin lesiones traumáticas ni infiltrativas.
IMPRESIÓN: Derrame pleural laminar izquierdo.